TC de tórax

Hallazgos:
Árbol tráqueo-bronquial principal permeable. Aorta con placas de ateroma calcificadas parietales y de troncos supraaórticos. Aumento de calibre de aorta ascendente, mide 35 mm. Arteria pulmonar mide 30 mm a nivel del tronco. Pulmones sin imágenes de condensación. No se observa nodulos pulmonares mayores de 3mm. No se observa derrame pleural. No se observa linfonodos mediastínicos aumentados de tamaño. Corazón de tamaño normal. Calcificaciones en el plano valvular aórtico y mitral. Masa hipodensa de la cola del páncreas, lobulada, bien definida, con calcificaciones de aproximadamente 60 x 74 mm. ha experimentado discreto crecimiento con respecto a tomografia previa del año 2010. Asimetría en el tamaño renal, con riñón izquierdo de menor tamaño. Hipercifosis dorsal.

Impresión diagnóstica:
Ectasia de aorta ascendente. Ateromatosis cálcica aórtica y de troncos supraaórticos. Lesión focal de la cola del páncreas. Asimetría en el tamaño renal, con riñón izquierdo de menor tamaño.